TC DE TÓRAX

DESCRIPCIÓN DE HALLAZGOS:
Tráquea y bronquios principales permeables. Las extensa áreas de consolidación visibles en estudio previo, han disminuido de densidad, y reemplazadas por áreas de opacidad reticular, opacidad en vidrio esmerilado, si bien estas áreas muestran una mayor extensión respecto a las áreas de consolidación que se veían en el estudio precedente. No se observa lesiones cavitadas. Ya no se ve derrame pleural a izquierda. En el mediastino persisten adenopatías subcarinales de leve menor tamaño que en estudio previo. Aorta y arteria pulmonar de calibre y trayecto normal. Corazón de tamaño normal, derrame pericárdico laminar. Disminución de la densidad del pool sanguíneo. No observo neumotórax. Catéter de hemodiálisis y vía venosa central a derecha con extremo distal en vena cava superior.

IMPRESIÓN:
Control de evolución de hemorragia pleural con disminución de la densidad de las áreas de consolidación parenquimatosa, si bien actualmente ocupando mayor extensión de parénquima pulmonar. No se observa lesiones cavitadas.